Informe de TC de tórax
Descripción de hallazgos: Aorta torácica de calibre normal. No se observa flap de disección, hematoma intramural ni cambios inflamatorios perivasculares. Placas de ateroma parcialmente calcificadas parietales en la aorta y en el origen de los troncos supraaórticos. Tronco arterial pulmonar de calibre normal, permeable, así como sus ramas principales. Arterias bronquiales prominentes, de hasta 2,5 mm, originándose en la aorta descendente. No hay evidencias de sangrado activo intratorácico. Leve cantidad de líquido y aumento de la densidad del tejido adiposo en el mediastino anterior, con algunas burbujas de gas, concordante con cambios postquirúrgicos. No se observa colecciones delimitadas. Corazón de tamaño normal. Mínimo derrame pericárdico. Calcificaciones coronarias. Linfonodos mediastínicos de tamaño normal. Catéter central derecho con extremo distal en aurícula derecha. Sonda enteral avanzada a abdomen. Derrame pleural laminar izquierdo y moderado a derecha, este último con algunas burbujas de gas en la región posterior y contornos convexos hacia el lóbulo superior, presenta densidad cercana al agua, leve realce pleural y se extiende en hacia las partes blandas de la región axilar derecha, en relación con resecciones costales. Vía aérea principal permeable. Tubo traqueal a 28 mm de la carina. Atelectasia del lóbulo inferior derecho. Atelectasia parcial del segmento anterior de lóbulo superior izquierdo y del lóbulo medio. Cambios postquirúrgicos en el lóbulo superior derecho. Severo enfisema pulmonar. Tubo pleural derecho con extremo distal en la región posterosuperior del espacio pleural. Moderado enfisema de partes blandas cervical inferior y de la pared torácica anterior. Signos de resección de 2do a 4to arcos costales anteriores derechos. Fractura cabalgada del sexto arco costal anterior derecho y pequeñas fracturas no desplazadas de tercero al sexto arco costales anteriores izquierdos Sobredistensión vesicular. Leve cantidad de líquido libre peritoneal perihepático y periesplénico. Leve edema periportal.
Impresión diagnóstica: Derrame pleural derecho moderado loculado, con extensión a las partes blandas de la región axilar. Derrame pleural laminar izquierdo y leve ascitis. Severo enfisema pulmonar. Ateromatosis aortocoronaria. Atelectasias bilaterales. Enfisema de partes blandas de la pared torácica y cambios de aspecto postquirúrgico en el mediastino. Signos de resecciones costales anteriores derechas y fracturas costales bilaterales. Sobredistensión vesicular.